Informe de TC de tórax

Hallazgos:
Artefactos de movimiento. Árbol traqueo-bronquial principal permeable. Engrosamiento bronquial. Engrosamiento septal interlobulillar liso de predominio apical. No se observan nódulos mayores de 3 mm. Derrame pleural derecho leve asociado a opacidades basales en vidrio esmerilado que pueden traducir atelectasias pasivas. Bandas atelectasicas basales derechas. Pericardio sin alteraciones. Cardiomegalia. Grandes vasos mediastínicos de trayecto y calibre normales. Ateromatosis aortica y de arterias coronarias. No se observan linfonodos mediastínicos aumentados de tamaño. Lesiones osteoliticas en el cuerpo vertebral de T6 y T8. En imagenes de abdomen superior se observan algunos signos de daño hepatico y renal cronicos y ascitis.

Impresión:
Engrosamiento septal liso de predominio apical reflejando fenomenos congestivos. Derrame pleural derecho leve asociado a atelectasia pasiva. Bandas atelectasicas basales derechas. Cardiomegalia. Ateromatosis aortica y de arterias coronarias. Lesiones osteoliticas en el cuerpos vertebrales de T6 y T8 . Signos de daño hepatico y renal cronico. Ascitis.